Tomografía computada de tórax

Descripción de hallazgos:
Árbol traqueo-bronquial principal permeable. Pulmones adecuadamente insuflados. No se identifican imágenes de condensación ni nódulos. Densidades lineales de aspecto residual en segmentos basales del LII. En el segmento basal posterior del LII se observa un pequeño foco reticular de 12 mm de diametro(imagen 214). Corazón de tamaño normal. Grandes vasos mediastínicos de calibre y trayecto normales. No se identifican linfonodos mediastínicos aumentados de tamaño. Esqueleto torácico sin lesiones óseas traumáticas ni destructivas. Foco de enostosis a la cabeza humeral izquierda.

Impresión:
Estudiado sin evidencias de metástasis de primario conocido. Foco reticular en el lóbulo inferior izquierdo que se sugiere controlar.